TOMOGRAFÍA COMPUTADA DE TÓRAX

HALLAZGOS:
Tráquea y bronquios principales permeables. Marcado engrosamiento parietal bronquial del lóbulo superior derecho y lóbulo medio. No se observa focos de condensación. Disminución de volumen del lóbulo superior derecho. Masa sólida hiliar derecha, que se extiende al mediastino paratraqueal inferior derecho y subcarinal, mide aproximadamente 7 cm en su eje mayor el plano axial, determina amputación de ramas de la arteria pulmonar para el lóbulo superior y de la vena pulmonar superior, además de comprimir la vena cava superior. Opacidades en vidrio esmerilado y reticulares subpleurales de predominio basal, marcadamente asimétricas con significativo mayor compromiso a derecha, asociadas bronquiolectasias por tracción ya descritas y un foco de panalización que en el lóbulo inferior derecho. Leve enfisema pulmonar paraseptal, también de predominio derecho. Nódulos de contornos lobulados bien delimitados de ubicación subpleural en el lóbulo medio y el lóbulo superior derecho, de densidad de partes blandas y sin realce significativo tras administración de medio de contraste, que en promedio miden 20 mm. No se observa derrame pleural. Adenopatías mediastínicas bilaterales paratraquales superiores derechas e inferiores bilaterales, prevasculares, subaórticas, subcarinales, paracardíacas derechas e hiliares bilaterales, varias de ellas presentan calcificaciones gruesas, especialmente en el hilio derecho. Linfonodo calcificado en el hilio izquierdo. Esqueleto torácico sin lesiones traumáticas ni destructivas. Nódulo sólido tiroideo izquierdo de 18 mm. Hígado aumentado de tamaño, principalmente expensas del lóbulo izquierdo, de bordes romos. Nódulo suprarrenal izquierdo de 28 mm, con densidad espontánea de 6 UH, compatible con adenoma.

IMPRESIÓN:
Masa sólida hiliar derecha y mediastínica, asociada a adenopatías mediastínicas, de aspecto neoplásico. Enfermedad pulmonar intersticial asimétrica, con elementos de fibrosis. Nódulos sólidos subpleurales derechos, de naturaleza indeterminada. Leve enfisema pulmonar. Ateromatosis aortocoronaria. Algunos signos de daño hepático crónico. Nódulo tiroideo izquierdo.